HALLAZGOS:
Vía aérea central permeable. Pequeñas imágenes nodulares sésiles endoluminales en la tráquea y bronquio fuente izquierdo que miden hasta 6 mm, que no se modifican con la tos. No se observa focos de condensación ni nódulos sospechosos. Pequeños nódulos calcificados menores de 2 mm bilaterales, benignos. Ascenso del hemidiafragma derecho. Bandas atelectásicas en el lóbulo medio y basal derecha, asociadas a bronquiectasias cilíndricas y bronquielectasias periféricas. Leve enfisema paraseptal. No se observa derrame pleural ni pericárdico. Corazón de tamaño normal. Calcificación de arterias coronarias. Grandes vasos mediastínicos de calibre conservado. Aorta elongada con algunas calcificaciones parietales a nivel del arco aórtico, aorta descendente y troncos supraaórticos. No se observa adenopatías mediastínicas, hiliares ni axilares. Tampoco se identifica lesiones óseas infiltrativas. Leve espondilosis dorsal. Persiste la sobredistensión vesicular con aumento de atenuación del tejido adiposo adyacente y la colección subfrénica derecha, descritas en exámenes previos.

IMPRESIÓN DIAGNÓSTICA:
Lesiones polipoideas endoluminales en tráquea y bronquio fuente izquierdo, que pueden estar en contexto de papilomatosis laringotraqueal. Bandas atelectásicas de aspecto crónico basales derechas. Leve enfisema pulmonar. Ateromatosis aortocoronaria y de troncos supraaórticos. Signos de colecistitis aguda.